Hallazgos: Árbol traqueo-bronquial principal permeable. Nódulo pulmonar sólido de 2 mm en el lóbulo medio (imagen 199), sin cambios. No han aparecido otros nódulos. También persiste sin cambios la pequeña imagen en vidrio esmerilado 5 mm del lóbulo superior izquierdo. No se identifica focos de condensación. Superficies pleurales y pericardio sin alteraciones. Corazón de tamaño normal. Calcificaciones coronarias. Grandes vasos mediastínicos de trayecto y calibre normales. Reservorio de quimioterapia en región pectoral derecha con extremo distal del catéter en vena cava superior. No se observa linfonodos mediastínicos aumentados de tamaño. Esqueleto torácico sin lesiones infiltrativas evidentes. Nódulos tiroideos bilaterales, de hasta 7 mm a derecha.
Impresión: Examen sin variaciones significativas.